HALLAZGOS:
El nacimiento de las arterias coronarias es normal. La medición del calcio coronario es de 0 UA. Árbol traqueo-bronquial principal permeable. Escasas imágenes de enfisema paraseptal. Pequeño nódulo solido de 4 mm en el segmento apicoposterior del LSI. Superficies pleurales y pericardio sin alteraciones. No se observa derrame pleural. Corazón de tamaño normal. Aorta y arteria pulmonar de calibre normal. No se observa adenopatías mediastínicas. Esqueleto torácico sin lesiones traumáticas ni infiltrativas evidentes. Lesiones focales hepáticas hipodensas, posiblemente quísticas. Nódulos esplénicos calcificados, con aspecto de granulomas.

IMPRESIÓN:
Puntaje de calcio de 0 UA. Enfisema paraseptal leve. Pequeño nódulo pulmonar de naturaleza indeterminada. Lesiones focales hepáticas, posiblemente quísticas. Nódulos esplénicos calcificados, con aspecto de granulomas.